Hallazgos:
Árbol tráqueo-bronquial principal permeable. Pulmones adecuadamente insuflados, sin imágenes de condensación. Persiste el nódulo de 5 mm en el lóbulo superior izquierdo, con leve retracción cisural, sin cambios. Superficies pleurales y pericardio sin alteraciones. Corazón de tamaño normal. Grandes vasos mediastínicos de trayecto y calibre normales. No se observan linfonodos mediastínicos aumentados de tamaño. Algunos linfonodos hiliares izquierdos calcificados. Esqueleto torácico sin lesiones traumáticas ni infiltrativas evidentes. Incidentalmente se observa litiasis renal izquierda, no obstructiva.

Impresión diagnóstica:
Nódulo pulmonar izquierdo, sin cambios respecto a estudio previo. Nefrolitiasis izquierda no obstructiva.